Hallazgos:
Foco de condensación en el segmento basal del lóbulo inferior derecho. También se observa un pequeño foco de condensación periférico en el segmento lingular inferior y en el segmento basal lateral del lóbulo medio. En este último se observa también algunas bronquiectasias cilíndricas. Nódulo de 5 mm de diámetro en el límite entre el segmento anterior y posterior del lóbulo superior derecho. Nódulo de 4 mm de diámetro en el segmento ápico posterior del lóbulo superior izquierdo. Nódulo de 5 mm de diámetro en el segmento basal y antero medial del lóbulo inferior izquierdo. Nódulo de 4 mm de diámetro en el segmento superior del lóbulo inferior izquierdo. El árbol traqueo bronquial principal se observa permeable. Las estructuras vasculares mediastínicas no presentan alteraciones, salvo algunas placas calcificadas en las paredes aórticas. Linfonodos mediastínicos paratraqueales y aorto pulmonares, dos de ellos de aproximadamente 11 mm de diámetro en el eje menor. Los restantes todos menores de 10 mm en el eje menor. Calcificaciones en arterias coronarias. Cámaras cardiacas de tamaño normal.

Impresión diagnóstica:
Imágenes compatibles con focos neumónicos. Pequeños nódulos pulmonares de naturaleza indeterminada.